Informe de TC de tórax

Descripción de hallazgos:
Gran masa hiliar derecha de aspecto neoplásico de 50 x 67 x 56 mm que estenosa la vía aérea en bronquios para el segmento anterior del lóbulo superior del LSD y disminuye significativamente el calibre de la arteria interlobar. Se asocia a masa periferica pulmonar de 35 mm en segmento posterior del LSD, con bordes especulados que engrosa levemente la superficie pleural adyacente y otro nodulos de 12 mm aipcal del LSD y un pequeño nodulo de 5 mm en LID Ademas se observa engrosamiento del intersticio peribroncovascular en estos segmentos comprometidos. Foco de relleno alveolar en segmento posterior del LSD. Pericardio sin alteraciones. Corazón de tamaño normal. Grandes vasos mediastínicos de trayecto y calibre normales. Linfoadenopatias de hasta 11 mm mediastínicas paratraqueales. Esqueleto torácico sin lesiones. Quiste renal izquierdo.

Impresión:
Masa pulmonar e hiliar derechas de aspecto neoplásico según lo descrito con compromiso de vía aérea y arteria interlobar a este nivel. Linfoadenopatias mediastínicas ipsilaterales. Foco de condensación posterior del lóbulo superior derecho. Quiste renal izquierdo.